Informe de TC de tórax
Hallazgos: Arbol tráqueo bronquial principal permeable. Nódulo de 2 mm. en el lóbulo medio, sin variaciones. Nódulo de 3 mm. en el segmento anterior del lóbulo superior izquierdo sin variaciones. Ha aparecido un nódulo periférico de 2 mm en el segmento anterior del lóbulo superior izquierdo. Bandas de aspecto atelectásico en ambas bases pulmonares. Derrame pleural bilateral, mayor a izquierda, sin variaciones significativas. Corazón de tamaño normal. Discreto aumento del derrame pericárdico. No se observa adenopatías mediastínicas. Aorta de la arteria pulmonar permeable y de calibre normal. Reservorio de quimioterapia en pared torácica superior izquierda, catéter con extremo distal a nivel de la vena cava superior.
Impresión: Nódulos pulmonares preexistentes estables en tamaño. Aparición de pequeño nódulo en segmento anterior del lobulo superior izquierdo. Aumento del derrame pericárdico.